Informe de TC de tórax

Hallazgos:
Árbol traqueo-bronquial principal permeable. Con leve engrosamiento bronquial difuso. Pulmones con extensas opacidades pulmonares de vidrio esmerilado, bilaterales, difusas y que comprometen todos los lóbulos pulmonares con un leve mayor predominio hacia los lóbulos inferiores, asociadas a condensaciones pequeñas, parcheadas y bilaterales con predominio en las bases pulmonares y con engrosamiento septal liso (grazy paving). No se identifican nódulos pulmonares mayores de 5 mm de diámetro. No se identifica derrame pleural. Pericardio sin alteraciones. Corazón de tamaño normal. Leve ateromatosis aórtico - coronario. Grandes vasos mediastínicos de trayecto y calibre normales. Linfonodo paratraqueal superior derecho aumentado tamaño de hasta 10 mm de diámetro. No se observan otros linfonodos mediastínicos aumentados de tamaño. Esqueleto torácico sin lesiones traumáticas ni infiltrativas evidentes. En los segmentos visibles del abdomen destaca algunos signos de daño hepático crónico, esplenomegalia y esteatosis hepática difusa.

Impresión:
Los hallazgos descritos son altamente sugerentes de neumonía multifocal por CoVID-19. Adenopatía paratraqueal derecha. Leve ateromatosis calcificada aórtico coronario. Signos de daño hepático crónico y esteatosis hepática. Esplenomegalia.